Descripción de hallazgos: Árbol tráqueo-bronquial principal permeable. Pulmones bien insuflados, sin sombras de condensación ni nódulos. Opacidades lineales subpleurales bibasales bilaterales. No se demostró panalización ni otros signos de fibrosis. Grandes vasos mediastínicos de trayecto y calibre normal. El tronco de la arteria pulmonar mide 25 mm de diámetro. No se observa derrame pleural ni neumotorax. No se observa linfonodos mediastínicos aumentados de tamaño. Corazón aumentado de tamaño a expensas del ventrículo izquierdo.
Impresión: Lineas subpleurales bibasales, hallazgo inespecífico que puede reflejar enfermedad intersticial inicial. Leve Cardiomegalia.